Descripción de hallazgos: Tubo orotraqueal monobronquial derecho. Derrame pleural bilateral leve. Atelectasia del lóbulo medio y lóbulo inferior derecho. Condensación en el lóbulo inferior izquierdo. Opacidad oval en vidrio esmerilado en el segmento anterior del lóbulo superior derecho. Leve engrosamiento septal y peribroncovascular. Grandes vasos mediastínicos de trayecto y calibre normal. No se observa linfonodos mediastínicos aumentados de tamaño. Corazón de tamaño normal. Dos vías venosas en troncos braquiocefálicos y una en vena cava superior. Sonda enteral avanzada hasta abdomen. Edema periportal. Esplenomegalia.
Impresión: Tubo traqueal monobronquial derecho. (Se notifica a enfermera UCI). Atelectasia de lóbulo medio y lóbulo inferior derecho. Foco de vidrio esmerilado en el LSD que puede ser de origen inflamatorio. Condensación basal izquierda inespecífica. Leve derrame pleural.